Descripción de hallazgos: Árbol traqueo-bronquial principal permeable. Pulmones adecuadamente insuflados, sin imágenes de condensación ni nódulos. Discretas atelectasias que comprometen ambos lóbulos inferiores, de predominio bibasal. Pequeño quiste aéreo aislado de 5 mm en el lóbulo superior derecho. Superficies pleurales y pericardio sin alteraciones. Corazón de tamaño normal. Grandes vasos mediastínicos de trayecto y calibre normales. Adenopatía paratraqueal inferior derecha de hasta 12 mm, de aspecto inespecífico. Fractura costal antigua en el cuarto arco posterior derecho.
Impresión: Escasas atelectasias subsegmentarias de predominio bibasal. Adenopatía paratraqueal inferior derecha, aislada, de aspecto inespecífico. Fractura costal antigua derecha.